ANTECEDENTES: CA de colon etapa 4. Control. Se cuenta con tomografías previas, la última de julio de 2017.
HALLAZGOS: Tráquea y bronquios permeables. Parénquima pulmonar sin focos de condensación. En el lóbulo medio persiste un nódulo de 3 mm sin cambios (imagen 143). Superficies pleurales sin engrosamientos o derrame. Aorta torácica y arteria pulmonar de calibre conservado. Vía venosa en vena cava superior. Corazón de tamaño normal. No se observan adenopatías hiliares o mediastínicas. Linfonodos cervicales inferiores y axilares normales. Estructura ósea sin lesiones destructivas o infiltrativas.
IMPRESIÓN DIAGNÓSTICA: Pequeño nódulo pulmonar derecho sin cambios.